HALLAZGOS:
Examen técnicamente adecuado, con buena opacificación de la arteria pulmonar y sus ramas. Se observa un defecto de llene central en arteria subsegmentaria posterior del lóbulo superior derecho. Tronco de la arteria pulmonar mide 29mm. Cámaras cardiacas de tamaño conservado, con relación VD/VI < 1. Grandes vasos mediastínicos de disposición normal. Múltiples placas ateromatosas en aorta y ramas principales. Catéter venoso central yugular interno izquierdo, con su extremo distal en vena innominada. Tubo endotraqueal bajo, insinuado en el bronquio derecho. Se identifican multiples imágenes focales en vidrio esmerilado, de distribución peribroncovascular. Focos de condensación - atelectasia bibasales, de moderada cuantía. Cambios postquirúrgicos en el lóbulo inferior derecho.Leve derrame pleural izquierdo. No se observan linfonodos mediastínicos aumentados de tamaño. Linfoadenopatías hiliares a derecha, de hasta 13mm. No hay derrame pericárdico. Lesión óseas expansivas que comprometen el arco posterior de la séptima costilla derecha y el anterior de la sexta y séptima costilla izquierda. Sonda enteral y gástrica sin alteraciones.

IMPRESIÓN:
Hallazgos compatibles con tromboembolismo pulmonar de aspecto reciente que compromete rama subsegmentaria posterior del lóbulo superior derecho. Múltiples focos en vidrio esmerilado, inespecíficos. Condensaciones - atelectasias bibasales. Derrame pleural izquierdo leve. Tubo endotraqueal insinuado en el bronquio fuente derecho. Catéter venoso central en vena innominada. Lesiones focales costales sugerentes de implantes secundarios.